Tomografía computada de tórax
Hallazgos: Tronco arterial pulmonar y de calibre normal, sin trombos en sus ramas principales. Aorta torácica de calibre normal, permeable, sin flap de disección ni hematoma intramural. No se observa malformaciones vasculares intratorácicas. Orígenes de troncos supraaórticos permeables y de calibre normal. Corazón de tamaño normal, no se observa derrame pericárdico. No se observaron adenopatías ni derrame pleural. Vía aérea principal permeable. No se identifica focos de condensación ni nódulos pulmonares de carácter sospechoso. No se observa lesiones óseas destructivas.
Impresión: Sin hallazgos patológicos.